TC de tórax

Hallazgos:
Tráquea y bronquios principales permeables. Engrosamiento bronquial difuso. Nódulos pulmonares derechos calcificados, benignos. Tenues opacidades lineales reticulares periféricas de extensión limitada, sin panalización ni bronquiectasias. No se observan focos de condensación ni nódulos pulmonares sospechosos. Superficies pleurales sin alteraciones. Corazón de tamaño normal. Pericardio fino. Grandes vasos mediastínicos de trayecto y calibre normal. Pequeñas placas ateromatosas de la aorta, calcificadas y no calcificadas, algunas de superficie irregular. No se observan linfonodos mayores de 10 mm. Esqueleto torácico sin lesiones traumáticas ni destructivas. Costillas cervicales bilaterales, a derecha fusionada con la primera costilla cervical. Nódulo tiroideo izquierdo de 3 mm.

Impresión:
Ateromatosis aórtica. Nódulo tiroideo izquierdo. Alteración pulmonar intersticial de extensión limitada y sin caracteres de especificidad.